Tomografía computada de tórax
Descripción de hallazgos: En el mediastino superior, en los compartimentos anterior y medio se visualizan múltiples burbujas de aire, de distribución aleatoria, no asociadas a presencia de colecciones ni cambios en la atenuación del tejido graso adyacente, de causa no precisable en especial sin conexión evidente con los planos cutáneos superficiales. Tráquea y bronquios principales permeables. No visualizado foco de condensación ni nódulos pulmonares. Sospechosos. Superficies pleurales y pericardio sin alteraciones. Corazón de tamaño normal. No se observa derrame pericárdico. Grandes vasos mediastínicos de trayecto calibre conservado. Tronco arteria pulmonar mide 26 mm. No se observan linfonodos mediastínicos aumentados de tamaño. Esqueleto toracico sin lesiones de aspecto agresivo.
Impresión: Neumomediastino de causa no precisada.